Hallazgos:
Tras la administración del medio de contraste yodado, se obtuvo adecuada opacificación del tronco y las ramas de la arteria pulmonar hasta el nivel subsegmentario. La arteria pulmonar mide 2,4 cm a nivel del tronco. No se observan defectos de llenado luminales sugerentes de trombo. Cámaras cardiacas de tamaño conservado, con relación ventrículo derecho/ventrículo izquierdo menor a 1. No se observa derrame pericárdico Aorta torácica y grandes vasos de calibre conservado, sin alteraciones. Campos pulmonares regularmente insuflados con atelectasias subsegmentarias bilaterales. Foco de condensación basal derecho comprometiendo los segmentos basales de LID Mínimo derrame pleural derecho. Linfonodos mediastínicos y preaorticos de hasta 11 mm, agrupados en región retrocardiaca derecha formando conglomerado de 42 mm.

Impresión diagnóstica:
Examen sin evidencias de tromboembolismo pulmonar. Foco de condensación basal derecho, compatible con foco neumónico. Derrame pleural derecho laminar. Adenopatias mediastinicas y preaorticas.